TC de tórax
Descripción de hallazgos: Árbol tráqueo bronquial principal permeable. Respecto a examen previo, destaca marcada progresión de enfermedad intersticial conocida, con aparición de panal de distribución difusa pero de predominio periférico y basal, asociado a broquiectasias y bronquelectasias por tracción, áreas de retículo intralobulillar y vidrio esmerilado. También se observan bronquiectasias en racimo, más evidentes en el lóbulo medio y en língula. Ha aumentado la severidad del enfisema paraseptal y, en menor medida, centroacinar apical bilateral. No se observa observo focos de condensación, derrame pleural ni neumotórax. Múltiples adenopatías mediastínicas superiores de hasta 12 mm. Aumento del diámetro de la arteria pulmonar hasta 35 mm. Aorta de calibre normal. Cardiomegalia, con aumento de diámetro de la aurícula derecha. Aorta y ramas supra aórticas principales de calibre conservado.
Impresión: Enfermedad intersticial difusa de aspecto cronico con patrón UIP. Signos de hipertensión pulmonar y cardiomegalia.